Hallazgos:
Arbol tráqueo bronquial principal permeable. Importante distorsión de la arquitectura pulmonar con retículo intralobulillar, tenue vidrio esmerilado y áreas de engrosamiento septal que se asocian a bronquiolectasias por tracción y focos de paralización, de predominio periférico, mayor hacia las bases. Tenue patrón en mosaico pulmonar bilateral. No se observa nódulos sospechosos ni imágenes de condensación. Bandas parenquimatosas con calcificaciones gruesas en los lóbulos superiores, de aspecto secuelar. No se observa derrame pleural. Corazón de tamaño normal. Calcificaciones coronarias. Grandes vasos mediastínicos de trayecto normal. La arteria pulmonar mide 25 mm. Placas de ateroma calcificadas en aorta torácica. Leve dilatación de arterias bronquiales dirigidas hacia el hilio pulmonar izquierda hasta 2, 5 mm. Adenopatías mediastínicas paratraqueales inferiores derechas, subcarinales e hiliares bilaterales de hasta 12 mm. Lesiones líticas de aspecto no agresivo en los cuerpos vertebrales T4 y T10, sugerentes de hemangiomas imagen hipodensa de aspecto no agresivo en el manubrio esternal.

Impresión:
Enfermedad pulmonar difusa fibrosante con patrón consistente con UIP. Adenopatías mediastínicas e hiliares bilaterales, que pueden estar en contexto de enfermedad de base. Ateromatosis aórtica y coronaria.